TC de tórax
Hallazgos: Examen técnicamente adecuado, con buena opacificación de la arteria pulmonar y sus ramas. No se observan defectos de llene en el árbol arterial pulmonar compatibles con trombos. Tronco de la arteria pulmonar de 25 mm de diámetro. Cámaras cardiacas de tamaño en límite normal-alto, con relación VD/VI < 1. Ateromatosis cálcica coronaria. Mínimo derrame pericárdico y pleural bilateral. Aorta de calibre normal, con placas de ateroma mixtos. No se observan linfonodos mediastínicos ni hiliares aumentados de tamaño, el mayor mide 7 mm a nivel paratraqueal derecho. Árbol traqueo-bronquial principal permeable. No se observan imágenes de condensación. Moderado enfisema centrolobulillar y paraseptal predominantemente en ambos lóbulos superiores. Barras y tornillos transpediculares en D10, D11 y D12, con elementos cementantes densos vertebrales.
Impresión diagnóstica: Examen sin evidencia de tromboembolismo pulmonar. Mínimo derrame pleural bilateral y pericárdico. Moderado enfisema pulmonar. Ateromatosis aortocoronaria.